HALLAZGOS: Tráquea y bronquios principales permeables y de calibre normal. Opacidades en vidrio esmerilado en ambos pulmones especialmente en las regiones centrales, hallazgo inespecífico que puede estar dado por algún grado de edema por distress respiratorio. Leve derrame pleural bilateral asociado a condensación basal posterior en lóbulos inferiores, que puede ser sólo de origen atelectásico. Ateromatosis aórtica y de arterias coronarias. Calcificación del anillo valvular mitral. Corazón de tamaño normal. Aumento del diámetro del tronco de la arteria pulmonar. No se observan linfonodos hiliares o mediastínicos aumentados de tamaño.
IMPRESIÓN: Leve derrame pleural bilateral asociado a condensación en segmentos posteriores que puede ser de origen atelectásico. La opacidad en vidrio esmerilado descrito es inespecífico, pueden estar relacionado con algún grado de distress respiratorio. Ateromatosis aórtica y de arterias coronarias.